Descripción de hallazgos:
Tráquea y bronquios principales permeables de calibre conservado. En el segmento apical del lóbulo superior derecho se observa un nódulo ovalado, de contorno lobulado, de 2,3 cm con densidad de partes blandas, que se ubica inmediatamente adyacente y contactando el mediastino. En el mediastino se visualizan adenopatías paratraqueales superiores, inferiores, subcarinales e hiliares, de hasta 2 cm de diámetro. En el segmento anterior del lóbulo superior se observa un nódulo de 7 mm. Nódulo de 3 mm en el segmento ápico posterior del lóbulo superior izquierdo. En los lóbulos inferiores se observa condensación subpleural de segmentos posteriores asociado a leve derrame pleural y bandas atelectásicas. En la língula se observa un foco de ocupación del espacio aéreo de morfología lineal gruesa. Ateromatosis aórtica. Arteria subclavia derecha aberrante pasando por detrás del esófago con un diámetro en su origen de 2 cm. Corazón de tamaño normal. No se observa derrame pericárdico. Glándulas suprarrenales normales. No se observan lesiones óseas.

Impresión:
Nódulo pulmonar en el lóbulo superior derecho de aspecto neoplásico asociado a adenopatías hiliares y mediastínicas ipsilaterales. Nódulo pulmonar derecho de 7 mm, que posiblemente corresponde a una lesión secundaria. Pequeño nódulo en el lóbulo superior izquierdo de aspecto indeterminado. Condensación en los lóbulos inferiores asociado a leve derrame pleural. Ateromatosis aórtica. Arteria subclavia derecha aberrante como variante.